TOMOGRAFÍA COMPUTADA DE TÓRAX
DESCRIPCIÓN DE HALLAZGOS: Se obtuvo adecuada representación del territorio arterial pulmonar con la inyección de contraste endovenoso. El tronco de la arteria pulmonar es de calibre normal. No se observan defectos de llene a este nivel subsegmentario. Parénquima pulmonar no muestra áreas de condensación ni nódulos. Arbol traqueobronquial principal permeable. No se demuestra derrame pleural. Derrame pericárdico de leve cuantía.
IMPRESIÓN: Sin evidencias de tromboembolismo pulmonar actual. Leve derrame pericárdico.